Informe de TC de tórax
Descripción de hallazgos: Árbol traqueo-bronquial principal permeable. Se han resuelto las opacidades en vidrio esmerilado que eran compatibles con hemorragia alveolar. Han aparecido múltiples nódulos de hasta 6 mm de distribución predominante peribroncovascular, con algunos de distribución perilinfática, los cuales muestran claro predominio a derecha. Estas opacidades nodulares tienden a confluir configurando focos condensación, los más significativos en lóbulo medio e inferior derecho. Discreto engrosamiento septal asociado en el lóbulo inferior derecho. Persiste el nódulo paracisural parcialmente calcificado en lóbulo inferior izquierdo de 17 mm y que oblitera algunas ramas subsegmentarias de los bronquios para el segmento anteromedial del lóbulo, sin cambios significativos. Corazón de tamaño normal. No se observa derrame pericárdico ni pleural. Prótesis endovascular en aorta descendente sin evidencia de leaks. Discreta disminución de tamaño de la lesión aneurismática paraaórtica derecha, que actualmente mide 18 mm, presenta un centro hipodenso y muestra posible comunicación con un bronquio subsegmentario (imagen 183). Leve ateromatosis parcialmente calcificada del arco aórtico y aorta descendente. Leve dilatación de aorta ascendente, que mide hasta 40 mm. Resto de los grandes vasos mediastínicos de trayecto y calibre normales. No se observan linfonodos mediastínicos aumentados de tamaño. Esqueleto torácico sin lesiones destructivas evidentes. Resto del estudio sin cambios.
Impresión: Resolución de las imágenes de opacidad en vidrio esmerilado sugerentes de hemorragia alveolar. Aparición de múltiples nódulos y focos de condensación con claro predominio en campo pulmonar derecho, que sugieran compromiso infeccioso. Dado evolución y patrón radiológico se sugiere incluir en el diagnóstico diferencial infección por micobacterias. Aneurisma de aorta descendente tratado y que en control actual muestra centro hipodenso y posible comunicación a la vía aérea ¿aneurisma micótico?